TC de tórax
Hallazgos: Árbol tráqueo-bronquial principal permeable. Pulmones bien insuflados, sin imágenes de condensación ni nódulos. Grandes vasos mediastínicos de trayecto y calibre normal. Tenues placas ateromatosas en arco aórtico. No se observa derrame pleural ni derrame pericárdico. Corazón de tamaño aumentado a expensas de las cámaras cardiacas derechas, especialmente la aurícula. Reemplazo adiposo en la pared del ápex ventricular izquierdo. La pared libe del ventrículo derecho está en íntimo contacto con el esternón. No se observa linfonodos mediastínicos aumentados de tamaño. Esqueleto óseo sin evidencia de lesiones destructivas ni infiltrativas.
Impresión diagnóstica: Cardiomegalia a expensas de las cámaras cardiacas derechas.